Tomografía computada de tórax
Descripción de hallazgos: Traquea y bronquios principales permeables. No hay adenopatías mediastínicas. Vasos del mediastino permeable de calibre normal. Como variante anatómica se observa una subclavia derecha aberrante. Corazón de tamaño normal sin derrame pericárdico. Calcificaciones en cayado aórtico Campos pulmonares con extensas áreas de consolidación con broncograma aéreo que comprometen ambos lóbulos inferiores en especial el izquierdo y que se asocian a leve derrame pleural bilateral.
Impresión: Condensaciones en ambos lóbulos inferiores de predominio izquierdo. Derrame pleural leve bilateral. Arteria subclavia derecha aberrante.